INFORME DE TC DE TÓRAX
HALLAZGOS: Árbol tráqueo-bronquial principal permeable. No se observa focos de condensación. Opacidades pulmonares bilaterales en vidrio esmerilado y reticulares, de distribución periférica y leve predominio basal. No se observa panalización. Algunas opacidades nodulares en vidrio esmerilado en el campo pulmonar derecho, nodulo mixto de 14 mm en el lóbulo medio. Grandes vasos mediastínicos de trayecto normal. Aumento de calibre de la arteria pulmonar hasta 32 mm. Placas de ateroma calcificadas parietales aórticas, con compromiso leve de la aorta ascendente y mayor del arco. No se observa derrame pleural. Linfonodos mediastínicos menores de 10 mm, algunos calcificados. Corazón de tamaño conservado. Calcificaciones en arterias coronarias. Prótesis valvular mitral. Alambres de cerclaje esternales. No se demostró contacto de estructuras cardiacas o grandes vasos a pared posterior del esternon. Electrodos epicárdicos.
IMPRESIÓN: Leve fibrosis cortical basal, focos en vidrio esmerilado posiblemente de origen inflamatorio, uno de ellos de densidad mixta amerita control con TAC en 3 meses pues no de puede descartar lesión neoplásica. Ateromatosis cálcica aórtica y de arterias coronarias.